DESCRIPCIÓN DE HALLAZGOS:
Árbol tráqueo-bronquial principal permeable. Secreciones en la traquea Grandes vasos mediastínicos de trayecto y calibre normal. Calcificaciones aórticas parietales. Opacidades lineales y en vidrio esmerilado periféricas de predominio basal posterior, asociadas a algunos bronquios dilatados, con aspecto de leve enfermedad intersticial Enfisema centrolobulillar y paraseptal leve. No se observa derrame pleural. Se observa linfonodos mediastínicos aumentados en número, el mayor de 7 mm de diámetro mayor. Corazón de tamaño normal. Lesión hipodensa levemente expansiva de la cabeza de la 12ª costilla izquierda de 10 mm con pérdida de definición de la cortical anterior.

IMPRESIÓN DIAGNÓSTICA:
Enfisema pulmonar. Signos de leve enfermedad intersticial. Pequeña lesión focal en la cabeza de la 12ª costilla izquierda. Se sugiere estudiar en forma dirigida si clínicamente se justifica